Tomografía computada de tórax

Hallazgos:
Árbol tráqueo-bronquial principal permeable. Grandes vasos mediastínicos de trayecto y calibre normal. La arteria carótida izquierda emerge del tronco arterial braquiocefálico derecho. Pequeñas placas calcificadas en el origen del tronco arterial braquiocefálico derecho y arteria subclavia izquierda. No se observa enfisema. Nódulo sólido de 3 mm en el segmento apical del LSD. Nódulo sólido de 4 mm en el segmento superior del lóbulo inferior derecho. Nódulo sólido de 7 mm en el segmento basal lateral del LII. Pequeños nódulos pulmonares calcificados de aspecto benigno. No se observa derrame pleural. No se observa linfonodos mediastínicos aumentados de tamaño. Corazón de tamaño normal.

Impresión diagnóstica:
Pequeños nódulos pulmonares sólidos de naturaleza indeterminada